Tomografía computada de tórax
Hallazgos: Vía aérea principal permeable. No se observa focos de condensación. Pequeñas imágenes quísticas pulmonares a derecha de 6 mm, inespecífias. Nódulo en vidrio esmerilado en el segmento lateral del lóbulo medio de 6 mm, que impresiona sin variaciones de tamaño respecto a examen previo. No se observa derrame pleural. Grandes vasos del mediastino de trayecto y calibre conservados. Corazón de tamaño normal. Linfonodos mediastínicos de tamaño normal. Linfonodo hiliar derecho de 7 mm, sin cambios, inespecífico. Esqueleto sin lesiones destructivas.
Impresión: Nódulo en vidrio esmerilado persistente en el lóbulo medio, estable en tamaño.